Tomografía computada de tórax

Hallazgos:
Árbol tráqueo-bronquial principal permeable. No visualizo focos de condensación ni nódulos pulmonares de aspecto sospechoso No se observa derrame pleural. No se observa linfonodos mediastínicos aumentados de tamaño. Corazón aumentado de tamaño a expensas de cavidades izquierdas. Derrame pericárdico de moderada cuantía. Tronco de la arteria pulmonar mide 34 mm. Dispositivo de desfibrilador implantable con electrodo posicionado en ventrículo derecho Elementos de densidad metálica segmentos bajos de columna cervical y en columna dorsal.

Impresión diagnóstica:
Cardiomegalia a expensas de cavidades izquierdas. Moderado derrame pericárdico. Signos de hipertensión pulmonar.